Tomografía computada de tórax
Hallazgos: Obs enfermedad intersticial. Hallazgos. Vía aérea principal permeable. Pulmones hiperinsuflados. No se observa focos de condensación ni nódulos de morfología sospechosa. Leve enfisema pulmonar paraseptal y centrolobulillar. Retículo subpleural bilateral con gradiente craneocaudal, asociado a bronquiolectasias por tracción y a áreas de panalización en el lóbulo inferior derecho. Glándula tiroides con nódulos hipodensos bilaterales y un nódulo ístmico calcificado. Grandes vasos mediastínicos permeables y de calibre conservado. Placas de ateroma calcificadas y no calcificadas aórticas y en troncos supraaórticos. Corazón de tamaño normal. Calcificaciones coronarias, no se observa derrame pericárdico. Tampoco derrame pleural. Linfonodos mediastínicos de tamaño normal. Sin lesiones óseas de carácter destructivo.
Impresión: Enfisema pulmonar y enfermedad intersticial difusa, con patrón compatible con UIP. Ateromatosis aortocoronaria. Nódulos tiroideos.